Informe de TC de tórax
Hallazgos: Se obtiene adecuado opacificación de la arteria pulmonar y sus ramas. Tronco de la arteria pulmonar dilatado, mide 3,9 cm de diámetro. No observo imágenes endoluminales sugerentes de trombosis. Árbol tráqueo-bronquial principal permeable. No se observan imágenes de condensación. Fina banda atelectásica del lóbulo medio derecho. No se observan nódulos pulmonares. Patrón en mosaico an ambos campos pulmonares, probablemente secundarioa perfusión- Derrame pleural leve a moderado derecho. Corazón aumentado de tamaño, con dilatación de ventrículo y aurícula izquierda. Relación VD/VI menor a 1. No se observa derrame pericárdico. Adenopatías paratraqueales y subcarinales de hasta 16 mm. Algunas placas ateromatosas calcificadas aorta torácica. En segmentos visibles de higado, se observa un aumento de tamaño del lóbulo izquierdo y caudado, de contornos nodulares. Sin lesiones focales evidentes.
Impresión: Examen negativo para TEP. Dilatación de cámaras izquierdas, que puede estar en el contexto de insuficiencia cardiaca asociada a signos de hipertensión pulmonar. Adenopatías mediastínicas. Signos de daño hepático crónico. Derrame pleural derecho leve a moderado.